Hallazgos:
Vía venosa central yugular interna derecha, con su extremo distal en al vena cava superior. Tubo endotraqueal, con su extremo distal a 29 mm de la carina. Árbol traqueo-bronquial principal permeable. Pulmones parcialmente insuflados. Condensaciónes-atelectasicas basales posteriores de ambos lóbulos inferiores, asociado a leve derrame pleural bilateral. Discretas opacidades en vidrio esmerilado bibasales, inespecíficas. Bandas atelectasicas subsegmentarias de ambos lóbulos inferiores y medio. Imagen nodular sólida en el segmento posterior del LSD, que mide 10 mm, asociado a leve engrosamiento pleural adyacente. Superficies pleurales y pericardio sin alteraciones. Corazón de tamaño normal. Grandes vasos mediastínicos de trayecto y calibre normales. Ateromatosis parietal calcica aortica y del origen del origen de los grandes vasos supraaorticos. Adenopatías mediastinicas pretraqueales y subcarinales, de hasta 23 mm. Incidentalmente se observa nódulo tiroideo izquierdo, heterogéneo, que mide 7 mm.

Impresión:
Condensaciónes-atelectasicas basales posteriores de ambos lóbulos inferiores, asociado a leve derrame pleural bilateral. Bandas atelectasicas subsegmentarias de ambos lóbulos inferiores y medio. Nódulo solidó del segmento posterior del LSD, de naturaleza indeterminada. Adenopatías mediastinicas pretraqueales y subcarinales, inespecificas. Nódulo tiroideo izquierdo, se sugiere evaluar con ecografía.